INFORME DE TC DE TÓRAX

HALLAZGOS:
Vía aérea principal permeable. Enfermedad pulmonar intersticial difusa de predominio periférico y en bases pulmonares con múltiples bronquiectasias, bronquielectasias por tracción y panal de distribución parcheada, mayor en los lóbulos inferiores. En las regiones superiores predomina el retículo periférico. No se identifican focos de condensación o signos de atrapamiento aéreo. Nódulo sólido de 5 mm en el segmento anterior del LSD (imagen 110), de contorno bien delimitado. Derrame pleural marginal bilateral. Corazón de tamaño normal. No se identifica derrame pericardico significativo. Calcificación de arterias coronarias. Grandes vasos mediastínicos de trayecto y calibre normales. Calcificaciones parietales de la aorta y origen de la carótida común izquierda. No se observan linfonodos mediastínicos aumentados de tamaño. No se identifica lesiones óseas traumáticas ni destructivas. Calcificación en el subcutáneo de la región pectoral derecha de 9 mm.

IMPRESIÓN DIAGNÓSTICA:
Enfermedad pulmonar intersticial difusa con patrón de neumonía intersticial usual (UIP). Nódulo pulmonar sólido en lóbulo superior derecho, de aspecto indeterminado. Se sugiere controlar en 6-12 meses. Ateromatosis aortocoronaria y de vasos supraaórticos.